Informe de TC de tórax
Descripción de hallazgos: Corazón y principales estructuras vasculares mediastínicas de calibre normal. No observo linfoadenopatías hiliares, ni mediastínicas. Clips en region retrocrural. No hay derrame ni engrosamientos pleurales, o pericárdico. La tráquea y los grandes bronquios son de calibre normal, permeables. Bronquiectasias aisladas. Parénquima pulmonar de volumen y arquitectura conservados, no hay signos de enfermedad pulmonar intersticial. Persiste nódulo de 3 mm del LSD (IMG 111 ) y pequeños quistes pulmonares sin cambios. Quiste en LII asociado a un nódulo solido de 5 mm, sin cambios significativos.
Impresión diagnóstica: Sin cambios significativos respecto a estudio previo.